Hallazgos: Árbol traqueo-bronquial principal permeable. No se observan imágenes de condensación. Discreta banda atelectásica basal lateral derecha .No se observan nódulos. Leve patrón en mosaico bilateral de menor cuantía que en estudio previo. Fase espirativa sin alteraciones significativas. Pequeña calcificación subpleural en el LID, sin cambios. Resto de las superficies pleurales y pericardio sin alteraciones. Corazón de tamaño normal. Tronco de la arteria pulmonar mide 31 mm, de significativo menor diámetro que en estudio previo. Resto de los grandes vasos mediastínicos de calibre normales. Aorta elongada. No se observan linfonodos mediastínicos aumentados de tamaño. Esqueleto torácico sin lesiones traumáticas ni infiltrativas evidentes. Deformidad de la caja torácica por incurvación escoliótica de convexidad derecha, con barra de fijación en columna torácica.
Impresión: Resolución de imagen nodular del lóbulo inferior derecho. Reducción de los signos de hipertensión pulmonar, con tronco arterial pulmonar levemente dilatado en el presente control.